Hallazgos:
Examen técnicamente adecuado, con adecuada opacificación de la arteria pulmonar y sus ramas. Defecto de llene en rama subsegmentaria del árbol arterial pulmonar para el segmento medial del lóbulo medio, con una imagen de condensación distal. No se identifican otros defectos de llene compatibles con trombos. Dilatación del tronco de la arteria pulmonar, que mide 36 mm de diámetro. Aorta torácica de calibre normal, con calcificaciones en aorta ascendente, arco y segmento ascendente. Troncos supraaórticos también muestran calcificaciones y se observan algo elongados, particularmente la arteria subclavia derecha. Dilatación de ambas aurículas. Cámaras ventriculares de tamaño conservado, con relación VD/VI < 1. Calcificaciones en arterias coronarias. Árbol traqueo-bronquial principal permeable. Pericardio fino, sin derrame significativo. Vidrio esmerilado de distribución predominante central y en regiones declives, asociado a engrosamiento liso de los septos y del intersticio peribroncovascular, mayor hacia las bases. También existe un pequeño foco de condensación y vidrio esmerilado en la periferia del lóbulo superior derecho. Derrame pleural bilateral de moderada cuantía, con densidad líquida, sin signos de loculación y mayor a derecha. Linfonodos del mediastino menores de 10 mm. Esqueleto torácico sin lesiones de aspecto agresivo. Acuñamiento de T12 con erosión de la plataforma inferior y secuelas de fracturas consolidadas en arco costales anteriores bilaterales.

Impresión diagnóstica:
Imagen sugerente de un pequeño tromboembolismo de ramas subsegmentarias del segmento medial de la língula, con foco de condensación distal. No se observan signos tomográficos de sobrecarga ventricular derecha. Opacidades pulmonares y engrosamiento septal, como signos de edema pulmonar. Dilatación biauricular. Dilatación de la arteria pulmonar, que puede reflejar hipertensión pulmonar. Derrame pleural bilateral de moderada cuantía. Ateromatosis aortocoronaria y de vasos supraaórticos.